Hallazgos:
Examen limitado por artefactos de movimiento. Pulmones hipoinsuflados. Tráquea y bronquios principales impresionan permeables. Áreas de vidrio esmerilado en segmentos anteriores de ambos lóbulos superiores, lóbulo medio y língula y otros pequeños focos de vidrio esmerilado en ambos lóbulos inferiores. No se observan focos de condensación pulmonar. Atelectasias subsegmentarias bilaterales. Superficie pleural y pericárdica sin alteraciones. Corazón impresiona de tamaño normal. Ateromatosis calcificada en ambas arterias coronarias. Grandes vasos mediastínicos sin alteraciones. Acentuada ateromatosis aórtica. Adenopatías paratraqueales bajas derechas e izquierdas de hasta 12 mm de diámetro. Gran hernia hiatal, con ascenso del fondo cuerpo gástrico al tórax. Osteoporosis difusa, con fracturas por aplastamiento de múltiples cuerpos vertebrales dorsales. No se observan lesiones óseas de aspecto agresivo.

Impresión diagnóstica:
Focos de vidrio esmerilado bilaterales, de aspecto inflamatorio - Infeccioso. Ateromatosis aortocoronaria. Adenopatías paratraqueales bajas derechas e izquierdas, inespecíficas. Gran hernia hiatal. Múltiples fracturas por aplastamiento de cuerpos vertebrales dorsales.